TOMOGRAFÍA COMPUTADA DE TÓRAX

DESCRIPCIÓN DE HALLAZGOS:
Artefacto por movimiento respiratorio, que disminuye la calidad de imagen. Tráquea y bronquios principales permeables. Tubo traqueal en posición baja, a 8 mm de la carina. Contenido mucoso endotraqueal, engrosamiento bronquial y tapones mucosos principalmente en bronquios del lóbulo superior derecho y bronquios segmentarios posteriores del lóbulo inferior izquierdo. Focos de condensación y atelectasia en el segmento posterior del lóbulo inferior izquierdo y peribroncovascular del lóbulo inferior derecho, de significativo menor tamaño que en examen previo del 7 de septiembre de 2017. No se observa imágenes de nódulos sospechosos. Leve derrame pleural izquierdo. Superficie del pericardio sin alteraciones. Corazón de tamaño normal. Grandes vasos mediastínicos de trayecto y calibre normales. Linfonodos para-cardíaco derecho y retro-crurales derechos de 6 mm. Esqueleto torácico sin lesiones infiltrativas. Sonda enteral infradiafragmática.

IMPRESIÓN DIAGNÓSTICA:
Focos de condensación y atelectasia bibasales en franca regresión. Derrame pleural izquierdo leve. Pequeñas adenopatías mediastínicas, inespecíficas. Tubo traqueal en posición baja.